Informe de TC de tórax
Descripción de hallazgos: Árbol traqueo bronquial principal permeable, con algunas imágenes densas en sus porciones declive principalmente a nivel del bronquio fuente derecho, sugerente de secreciones. Tubo endotraqueal ubicado a 88 mm de la carina. Algunas imágenes de dilatación bronquial bilaterales, compatibles con bronquiectasias. Atelectasia parcial de los lóbulos inferiores, de predominio a izquierda. Moderado derrame pleural bilateral, algo mayor a izquierda, con densidad de líquido. Algunas áreas de enfisema centrolobulillar. A nivel del cuarto espacio intercostal derecho se observa un tubo de drenaje con extremo distal lateral en el lóbulo superior derecho. Enfisema de las partes blandas torácicas derechas, con extensión a la fosa axilar ipsilateral. Aumento de la densidad y burbujas de gas en el tejido adiposo cervical y del mediastino anterior, con un tubo de drenaje en mediastino anterior. No se observan imágenes de colecciones francas. Esternotomía con tres alambres continuos. No se observan linfonodos mediastínicos mayores de 10 mm. Grandes vasos mediastínicos de calibre normal, la aorta ascendente mide 33 mm y el tronco de la arteria pulmonar 25 mm. Ateromatosis cálcica aórtica, de troncos supraaórticos y de arterias coronarias. Catéter yugular derecho con extremo en vena cava superior. Corazón de tamaño normal. Escaso derrame pericárdico. Sonda enteral avanzada a abdomen. Esqueleto óseo torácico sin alteraciones significativas. Como variante anatómica, costilla cervical derecha.
Impresión diagnóstica: Moderado derrame pleural bilateral. Atelectasia parcial de los lóbulos inferiores. Cambios post quirúrgicos mediastínicos y cervicales anteriores. Bronquiectasias bilaterales. Leve enfisema pulmonar. Leve derrame pericárdico. Ateromatosis cálcica aortocoronaria y de troncos supraaórticos.